Informe de TC de tórax
Descripción de hallazgos: Árbol traqueo-bronquial principal permeable. No se observan focos de condensación ni nódulos sospechosos. Pequeño nódulo calcificado basal posterior derecho, benigno. Nódulos sólidos poligonales en el segmento basal anterior del LID (imagen 217) y basal lateral del LII (imagen 222) y lateral del lóbulo medio (imagen 143), con características de linfonodos intrapulmonares. Superficies pleurales y pericardio sin alteraciones. Corazón de tamaño normal. Calcificaciones coronarias. Grandes vasos mediastínicos de trayecto y calibre normales. El tronco de la arteria pulmonar ni 23 mm. Ateromatosis cálcica del arco aórtico. Tronco común para la carótida izquierda y el tronco braquiocefálico, como variante anatómica. No se observan linfonodos mediastínicos aumentados de tamaño. No se identifican lesiones óseas de aspecto agresivo. Hemangioma del cuerpo vertebral T2. Fracturas costales posteriores del 11º y 12º arcos costales derechos, de aspecto reciente y sin desplazamiento significativo. Cálculos en la vesícula biliar de hasta 55 mm. Imágenes hipodensas renales bilaterales de aspecto quístico, de hasta 20 mm a izquierda.
Impresión: Sin evidencia de diseminación torácica. Fracturas costales derechas de aspecto reciente. Ateromatosis aortocoronaria. Colecistolitiasis. Lesiones de aspecto quístico renales bilaterales.